INFORME DE TC DE TÓRAX

HALLAZGOS:
Artefacto de movimiento que dificulta la interpretación. Vía aérea central permeable. No se observan imágenes de condensación. Tenues opacidades reticulares subpleurales periféricas, posiblemente hipoventilatorias. Superficies pleurales y pericardio sin alteraciones. Corazón de tamaño normal. Grandes vasos mediastínicos de trayecto y calibre normales. Placas ateromatosas calcificadas en el arco aórtico y en la aorta descendente. No se observan linfonodos mediastínicos aumentados de tamaño. Esqueleto torácico sin lesiones de carácter destructivo.

IMPRESIÓN:
Examen sin hallazgos patológicos.